Tomografía computada de tórax

Descripción de hallazgos:
Árbol traqueo-bronquial principal permeable. No se observa imágenes de condensación. Nódulos pulmonares calcificados bilaterales, el de mayor tamaño hasta 3 mm, benignos. Varios nódulos de densidad de partes blandas (al menos 10), de ubicación subpleural y central, el de mayor tamaño 10 mm subpleural en el segmento basal anteromedial del lóbulo inferior izquierdo (imagen 260) No se observa derrame pleural ni pericárdico. Corazón de tamaño normal. Grandes vasos mediastínicos de trayecto y calibre normales. Ateromatosis cálcica subclavia derecha. No se observa linfonodos mediastínicos aumentados de tamaño. Fusión de cuerpos vertebrales C6 y C7 asociado a una imagen densa de 13 mm entre ambos. No se observa lesiones infiltrativas.

Impresión:
Nódulos pulmonares bilaterales de carácter indeterminado.